TC DE TÓRAX

DESCRIPCIÓN DE HALLAZGOS:
No se observan defectos de llene en el árbol arterial pulmonar compatibles con trombos. Tronco de la arteria pulmonar de diámetro normal. Cámaras cardiacas de tamaño conservado, con relación VD/VI < 1. Grandes vasos mediastínicos de calibre y trayecto conservado. Ateromatosis cálcica del cayado y aorta descendente. No se observan linfonodos mediastínicos aumentados de tamaño. Superficies pleurales y pericardio sin alteraciones. Árbol traqueo-bronquial principal permeable. Pulmones adecuadamente insuflados, condensación periférica con broncograma aéreo del segmento lateral del lóbulo medio. Focos de vidrio esmerilado peribroncovascular en el ápice del lóbulo superior izquierdo, segmentos posteriores del lóbulo superior derecho y ambos lóbulos inferiores. Esqueleto torácico sin lesiones.

IMPRESIÓN:
Examen sin evidencias de tromboembolismo pulmonar. Foco de condensación del lóbulo medio y pequeños focos de relleno alveolar bilaterales, compatibles con neumonía.